Hallazgos:
Árbol traqueo-bronquial principal permeable. Atelectasias subsegmentarias bibasales. Leve derrame pleural bilateral. No se observa derrame pericárdico. Corazón de tamaño normal. Calcificaciones de arterias coronarias. Grandes vasos mediastínicos de trayecto y calibre normales. Mínima calcificación de la pared aórtica. Catéter venoso yugular derecho con extremo distal en vena cava superior. No se observa linfonodos mediastínicos aumentados de tamaño. Esqueleto torácico sin lesiones traumáticas ni destructivas.

Impresión:
Atelectasias bibasales. Leve derrame pleural bilateral. Ateromatosis cálcica aorto-coronaria.